TC de tórax
Hallazgos: Tráquea y bronquios principales permeables y de calibre normal. En el parénquima pulmonar se observan algunas opacidades nodulares de contornos parcialmente definidos, peribroncovasculares que puede corresponder a un compromiso inflamatorio peribronquial. No se observan signos de compromiso intersticial. Superficies pleurales sin alteración. En el mediastino los grandes vasos y el corazón tienen configuración y tamaño normal. No se observan linfonodos mediastínicos mayores de 10 mm. Ateromatosis aórtica.
Impresión diagnóstica: Pequeñas opacidades pulmonares descritas que pueden corresponder a cambios inflamatorios peribronquiales. Compromiso pulmonar secundario atípico impresiona menos probable. Se sugiere control.